Informe de TC de tórax
Hallazgos: Árbol tráqueo-bronquial principal permeable. Engrosamiento de paredes bronquiales en los segmentos anterior y posterior del LSD, lóbulo medio y segmento superior del LID, en segmento apico anterior y língula del LSI. Tenue patrón en mosaico, con áreas parcheadas de menor densidad y vascularización. Pulmones sin imágenes de condensación. Pequeñas opacidades en vidrio esmerilado mal definidas en los segmentos posterior del LSD y apicoposterior del LSI, de aspecto indeterminado. No se observa derrame pleural. No se observan nódulos mayores de 4 mm. Nódulo calcificado de 7 mm en mediastino anterior izquierdo. Grandes vasos mediastínicos de trayecto y calibre normal. Corazón de tamaño normal. No se observa linfonodos mediastínicos aumentados de tamaño. Placas de ateroma calcificado en arco aórtico. Esqueleto óseo sin lesiones traumáticas ni destructivas.
Impresión diagnóstica: Signos inflamatorios bronquiales y de obstrucción de la vía aérea distal, que puede corresponder a una bronquiolitis constrictiva. Placas de ateroma calcificado en arco aórtico.